Informe de TC de tórax
Hallazgos: Árbol tráqueo-bronquial principal permeable. Grandes vasos mediastínicos de trayecto y calibre normal. Pulmones bien insuflados, con tenues áreas de opacidad en vidrio esmerilado periférico en segmentos dependientes. Nódulo en segmento superior del LID, que mide 5,7 mm. No se identifican otros nódulos. No se observa derrame pleural. Calcificaciones parietales en aorta. No se observa linfonodos mediastínicos aumentados de tamaño. Corazón de tamaño normal.
Impresión diagnóstica: Nódulo pulmonar , estable respecto a examen previo. Ateromatosis calcica de la aorta.